TC de tórax
Hallazgos: Leve artefacto por movimiento respiratorio. Vía aérea principal permeable, con leve engrosamiento difuso de las paredes bronquiales. No se observa focos de condensación. Bandas parenquimatosas cicatriciales en lóbulo medio y lóbulo inferior izquierdo. Nódulo sólidos (cuatro) en los segmento basal lateral y basal anteromedial del lóbulo inferior izquierdo de hasta 6 mm (imágenes 188, 194 y 196) sin cambios. Otro nódulo de 3 mm en el segmento anterior del lóbulo superior derecho (imagen 134), calcificado, benigno. Patrón de atenuación en mosaico pulmonar bilateral. Imágenes aisladas de enfisema paraseptal. No se observa derrame pleural. Superficie pleural lisa. Escasa representación de las venas yugulares internas. Restantes vasos del mediastino permeables y de calibre normal. Placas de ateroma calcificadas parietales aórticas. Reservorio de quimioterapia en hemitórax anterior izquierdo, con extremo distal de catéter insinuado en vena cava superior. Corazón de tamaño levemente aumentado, por leve crecimiento de las cámaras izquierdas. Calcificaciones del anillo mitral y el plano valvular aórtico, así como en las arterias coronarias. No se observa derrame pericárdico. Linfonodos mediastínicos de tamaño normal. No se observa lesiones óseas de aspecto agresivo.
Impresión: Nódulos pulmonares del lóbulo inferior izquierdo, sin cambios. Signos sugerentes de bronquiolitis constrictiva. Cardiomegalia leve. Ateromatosis aortocoronaria.